Informe de TC de tórax

Hallazgos:
Se compara con TAC previo del 28.12.09. Los dos nódulos de 3 mm de diámetro que habían aparecido en el segmento ápico posterior del lóbulo superior izquierdo ya no son visibles. No han aparecido nuevas imágenes nodulares. El árbol traqueo bronquial principal se observa permeable. No se observan linfonodos mediastínicos aumentados de tamaño. Cámaras cardíacas de tamaño normal. Estructuras vasculares mediastínicas sin alteraciones.

Impresión diagnóstica:
Examen sin evidencias de diseminación intratorácica de su enfermedad de base.